Hallazgos:
Vía aérea central permeable. Opacidades retículares periféricas bilaterales, que hacia los lóbulos superiores son de localización predominante subpleural y hacia las zonas medias y bases pulmonares muestran cierto mayor compromiso peribroncovascular. Se asocian a bronquiectasias y bronquiolectasias por tracción, particularmente mayores en língula, lóbulo medio y en ambos lóbulos inferiores. No se identifica panalización. Discreto vidrio esmerilado en relación a las zonas de mayor retículo. El estudio en espiración presenta áreas de atrapamiento aéreo difuso. Escasos nódulos sólidos, con uno de mayor tamaño de 5 mm ubicado en el segmento posterior del lóbulo superior derecho (imagen 92, serie 1). Granulomas calcificados basales izquierdos. No se aprecian focos de condensación. No se identifica derrame pleural ni pericárdico. Grandes vasos mediastínicos de calibre y trayecto conservados. Tronco de la arteria pulmonar de 27 mm. Ateromatosis calcificada aórtica y de vasos supraaórticos. Corazón aumentado de tamaño. Calcificaciones en planos valvulares aórtico y mitral y de vasos coronarios. No se identifica adenopatías mediastínicas. Fractura de la plataforma vertebral superior de T5 con acuñamiento anterior, sin compromiso del muro posterior.

Impresión diagnóstica:
Enfermedad pulmonar intersticial difusa fibrosante y áreas de atrapamiento aéreo, con patrón inconsistente para UIP. Nódulo sólido en lóbulo superior derecho, indeterminado. Cardiomegalia. Ateromatosis calcificada aórtica y de arterias coronarias.